INFORME DE TC DE TÓRAX

HALLAZGOS:
Vía aérea principal permeable. No se observa imágenes de condensación ni nódulos sospechosos. No se identifica derrame pleural ni neumotórax. Corazón de tamaño normal. No se observa derrame pericárdico. Grandes vasos mediastínicos de trayecto y calibre normales. No se observan linfonodos mediastínicos ni axilares aumentados de tamaño. Esqueleto torácico sin lesiones infiltrativas ni traumáticas evidentes

IMPRESIÓN:
Examen sin hallazgos patológicos.